Tomografía computada de tórax
Hallazgos: Arbol traqueobronquial principal permeable. No se observan imágenes de condensación ni nódulos pulmonares. Opacidades lineales bibasales, compatibles con líneas atelectásicas. No se observan imágenes de condensación ni derrame pleural. La aorta ascendente mide 42 mm. El tronco de la arteria pulmonar mide 28 mm. Placas calcificadas en arterias coronarias. Corazón de tamaño normal. No se observa derrame pericárdico. Linfonodos mediastínicos de tamaño normal. Nódulo tiroideo izquierdo sin cambios significativos. Signos degenerativos de columna torácica.
Impresión diagnóstica: Examen sin evidencias de diseminación intratorácica. .Ateromatosis coronaria. Leve dilatación de la aorta ascendente . Nódulo tiroideo izquierdo